TC de tórax
Descripción de hallazgos: Árbol traqueo-bronquial principal permeable. Pulmones sin imágenes de condensación. Nódulo sólido de contornos lobulados y definidos de 10 mm, en el segmento anterior del LSI (imagen 165). En el pulmón derecho se identifica al menos 4 imágenes nodulares sólidas menores de 3 mm. Superficies pleurales y pericárdica sin alteraciones. Mínimo enfisema paraseptal pulmonar. Corazón de tamaño normal. Grandes vasos mediastínicos de trayecto y calibre normales. No se observa linfonodos mediastínicos aumentados de tamaño. Esqueleto torácico sin lesiones infiltrativas evidentes. Acuñamiento anterior de cuerpos vertebrales dorsales bajos. Pequeña hernia hiatal y leve engrosamiento concéntrico del esófago torácico distal, asociado a linfonodos periesofágicos de hasta 8 mm. Lesión hepática hipodensa de 18 mm en el segmento IIB, parcialmente caracterizable en este estudio. Nódulo sólido suprarrenal izquierdo de 20 mm.
Impresión: Nódulos pulmonares bilaterales, con nódulo dominante en el lóbulo superior izquierdo, de naturaleza indeterminada. Mínimo enfisema pulmonar. Hernia hiatal. Acuñamiento vertebral dorsal inferior.